Hallazgos: Árbol traqueo-bronquial principal permeable. Persiste opacidad nodular en vidrio esmerilado en el segmento ápico-posterior del LSI de 12 mm (imagen 66), sin cambios. No se observan otros nódulos mayores de 4 mm. No se observa focos de condensación. Mínimo enfisema pulmonar paraseptal apical. No se observa derrame pleural ni neumotórax. Corazón de tamaño normal. No se observa derrame pericárdico. Grandes vasos mediastínicos de calibre y trayecto normales. Ateromatosis aórtica calcificada en todos sus segmentos, de las coronarias y del origen de los vasos supraaórticos. Signos de cirugía de revascularización miocárdica. No se observa linfonodos mediastínicos ni hiliares aumentados de tamaño. Suturas de esternotomía bien ubicadas indemnes. Esqueleto torácico sin lesiones óseas traumáticas ni destructivas. Cambios degenerativos de la columna dorso-lumbar.
Impresión: Nódulo en vidrio esmerilado persistente del lóbulo superior izquierdo, sospechoso de una lesión neoplásica. Ateromatosis aorto-coronaria y de vasos supraaorticos. Mínimo enfisema pulmonar.